Tomografía computada de tórax

Hallazgos:
Árbol traqueo-bronquial principal permeable. Tubo traqueal con extremo a 30 mm de la carina. Derrame pleural bilateral moderado, de mayor cuantía a derecha respecto a estudio previo, el cual presenta un borde levemente convexo. Han aparecido pequeños focos de condensación y opacidades en vidrio esmerilado en el parénquima que, de distribución preferentemente peribronquial, adyacente al derrame pleural en forma bilateral. Atelectasias pasivas, completa, de ambos lóbulos inferiores. Corazón de tamaño normal. Pericardio sin alteraciones. Grandes vasos mediastínicos de trayecto y calibre normales. Adenopatía paratraqueal inferior derecha de 11 mm de diámetro, Esqueleto torácico sin lesiones traumáticas ni infiltrativas evidentes. Secuela de fractura del sexto arco costal anterior derecho. Persisten ambos catéteres centrales derechos con extremo insinuado en vena cava superior y las dos sondas enterales con extremo infradiafragmático.

Impresión diagnóstica:
Opacidades de ocupación del espacio aéreo en ambos lóbulos superiores, probablemente de origen inflamatorio infeccioso. Derrame pleural derecho bilateral, de mayor cuantía hacia derecha. Atelectasias pasivas de ambos lóbulos inferiores.